TC DE TÓRAX

DESCRIPCIÓN DE HALLAZGOS:
Vía aérea principal permeable. Retículo intralobulillar y vidrio esmerilado, con aisladas bronquiolectasias por tracción bilaterales, de distribución periférica con predominio basal y posterior, sin signos de panalización y con algunas osificaciones dendriformes, de predominio a derecha. No se observa nódulos de morfología sospechosa. Placas pleurales calcificadas bilaterales con compromiso de la pleura mediastínica a derecha y diafragmática a izquierda. No se observa derrame pleural. Corazón de tamaño normal. Ateromatosis de vasos coronarios. Densas calcificaciones pericárdicas adyacentes al VI. Grandes vasos mediastínicos de calibre normal, permeables. El tronco de la arteria pulmonar mide 27 mm. Ateromatosis calcificada aórtica y de arteria subclavia izquierda. No se identifica linfonodos mediastínicos aumentados de tamaño. Masa cervical inferior sólida de 42 mm, que comprime la vena yugular interna ipsilateral y algunas adenopatías retrocrurales bilaterales. No se observa lesiones óseas traumáticas ni destructivas.

IMPRESIÓN:
Enfermedad pulmonar intersticial difusa fibrosante asociada a placas pleurales calcificadas, hallazgos que pueden estar en el contexto de enfermedad asociada a asbesto. Ateromatosis aortocoronaria y de vasos supraaórticos. Calcificaciones pericárdicas. Adenopatías cervical inferior izquierda y retrocrurales.